TC DE TÓRAX

HALLAZGOS:
Tráquea y bronquios fuentes permeables. Atelectasia completa del lóbulo izquierdo, con amputación del bronquio lobar inferior ipsilateral, que presenta contenido hipodenso que se extiende hasta las ramas periféricas. Pequeñas bandas atelectásicas basales derechas. No se observa imágenes de condensación ni nódulos mayores de 4 mm. Imagen nodular triangular subpleural lingular inferior de 6 mm. No se observa derrame pleural. Superficies pleurales sin alteraciones. Pericardio sin alteraciones. Corazón de tamaño normal. Calcificaciones en arterias coronarias. El tronco de la arteria pulmonar mide hasta 26 mm. Aumento de calibre de la aorta ascendente hasta 41 mm. Ateromatosis cálcica aórtica. No se observan linfonodos mediastínicos aumentados de tamaño. Pequeños nódulos hipodensos tiroideos bilaterales. Fractura por aplastamiento de la 12° vértebra dorsal y cambios de aspecto degenerativos. Secuela de fractura del octavo arco costal posterior izquierdo. Catéter venoso yugular derecho con extremo distal en vena cava superior distal. Quistes de aspecto simple hepáticos. Granulomas esplénicos.

IMPRESIÓN:
Atelectasia completa del lóbulo inferior izquierdo con signos de obstrucción bronquial, pudiera ser secundario a tapón de mucus. Dilatación de aorta ascendente. Ateromatosis cálcica aórtica y coronaria. Nódulos tiroideos. Fractura por aplastamiento de la 12° vértebra dorsal.